Descripción de hallazgos: Tráquea y bronquios principales permeables y de calibre normal. Leve imágenes de enfisema pulmonar con bulas en las regiones basales, de hasta 3,5 cm de diámetro, esta última ubicado en el lado izquierdo. Signos de enfermedad intersticial caracterizado por opacidades lineales periféricas de predominio cortical asociado a leve aumento de densidad en vidrio esmerilado, con algunas bronquiectasias por tracción en las regiones basales. No se observan signos de panalización, nódulos ni evidencias de atrapamiento aéreo. Superficies pleurales normales, grandes vasos de trayecto y calibre conservado. Placas de ateroma calcificadas en la pared aórtica. Corazón de tamaño normal. Linfonodos mediastínicos sin alteraciones.
Impresión: Enfisema pulmonar con bulas basales. Signos de enfermedad pulmonar intersticial sin características de UIP. Ateroesclerosis aórtica.